Tomografía computada de tórax
Hallazgos: Tráquea y bronquios centrales permeables. Tubo traqueal bien posicionado, leve cantidad de secreciones adosadas al lumen de la tráquea. Numerosos nódulos pulmonares de distintos tamaños, espiculados bilaterales correspondiendo los de mayor tamaño a una lesión de 14 mm. del segmento lateral del lóbulo medio y en área de consolidación central del lóbulo inferior derecho de unos 3 cm. condensación con broncograma mucoso del lóbulo inferior derecho. Derrame pleural bilateral que determina atelectasia de los lóbulos inferiores. Abundantes adenopatías supraclaviculares axilares derechas pre-vasculares paratraqueales superiores, inferiores y subcarinales, en la región aorto-pulmonar y paracardíacas. Adenopatías hiliares bilaterales. Abundantes adenopatías cervicales bajas. Corazón de tamaño normal. Derrame pericárdico de leve cuantía. Aorta torácica de calibre normal y permeable. Arteria pulmonar permeable. No observo neumotórax. Vía venosa supraclavia izquierda con extremo distal del catéter a nivel de la vena cava superior, la cual se ve permeable. Drenaje pleural percutáneo derecho con extremo distal en la cavidad pleural derecha a nivel del seno costofrénico. Abundantes lesiones óseas mixtas de predominio lítico en cuerpos vertebrales dorsales.
Impresión: Compatible con enfermedad neoplásica con diseminación nodal, pulmonar, ósea y probablemente pleural bilateral. Condensación del LID, podría ser post obstructiva.